TC de tórax

Descripción de hallazgos:
Árbol tráqueo-bronquial principal permeable. Grandes vasos mediastínicos de trayecto y calibre normal. Nódulo tiroideo izquierdo que mide 11 mm. Pulmones bien insuflados, con múltiples nódulos centrolobulillares, con morfología en árbol en brote en los segmentos anterior del LSD y en el segmento posterobasal del LID, y a nivel de la língula y segmentos postero y anterobasal del LII, asociado a leve engrosamiento peribronquial y discreto vidrio esmerilado a este nivel. No se observa derrame pleural. No se observa linfonodos mediastínicos aumentados de tamaño. Corazón de tamaño normal. Esqueleto torácico sin lesiones.

Impresión:
Compatible con bronquiolitis exudativa multifocal. Considerar entre los diagnósticos diferenciales infección por micobacterio atipico. Nódulo tiroideo izquierdo.